Tomografía computada de tórax
Descripción de hallazgos: Examen técnicamente adecuado, con buena opacificación de la arteria pulmonar y sus ramas. No se observa defectos de llene en el árbol arterial pulmonar compatibles con trombos. El tronco de la arteria pulmonar mide 23 mm de diámetro. Cámaras cardiacas de tamaño conservado, con relación VD/VI < 1. Grandes vasos mediastínicos de trayecto y calibre conservado. Se ha instalado un catéter venoso yugular izquierdo cuyo extremo distal se ubica en el arco de la vena ácigos. No se observa linfonodos mediastínicos aumentados de tamaño. Superficies pleurales y pericardio sin alteraciones. Arbol traqueo-bronquial principal permeable. Divertículo traqueal en su tercio superior, ya presente previamente. Significativa disminución del compromiso pulmonar bilateral, caracterizado por resolución de los múltiples focos de condensación, persistiendo algunas áreas de vidrio esmerilado de morfología redondeada y distribución predominantemente periférica en todos los lóbulos, de predominio en el segmento anterior del LSI. Algunas opacidades en banda en el LII. Esqueleto torácico sin lesiones de aspecto agresivo. Esplenomegalia leve, sin cambios.
Impresión: Examen sin evidencia de tromboembolismo pulmonar. Significativa disminución de las opacidades pulmonares.